TOMOGRAFÍA COMPUTADA DE TÓRAX
HALLAZGOS: Traquea y vía aérea central permeable, de calibre normales, sin lesiones luminales. Campos pulmonares poco insuflados, con atelectasia lineal de ambos lóbulos inferiores. Nódulo pulmonar de 5 mm en el lóbulo medio. Corazón y vasos mediastínicos de calibre y trayecto normales. No observo adenopatías mediastínicas. No hay derrame pleural ni pericárdico. No observo lesiones óseas sospechosas.
IMPRESIÓN: Sin evidencia de adenopatías mediastínicas. Pequeño nódulo pulmonar de aspecto indeterminado.